INFORME DE TC DE TÓRAX

HALLAZGOS:
Árbol traqueo bronquial principal permeable. Pulmones adecuadamente insuflados. No se observa foco de condensación. Opacidad parenquimatosa lineal en el segmento basal lateral del lóbulo inferior derecho (imagen 243), de aspecto hipoventilatorio. No se identifica nódulos mayores de 4 mm. Superficies pleurales y pericárdica sin alteraciones. Corazón de tamaño normal. Grandes vasos mediastínicos de calibre y trayecto conservado. Ateromatosis aortocoronaria calcificada. No se observa linfonodos mediastínicos mayores de 10 mm de diámetro menor. Esqueleto torácico sin lesiones traumáticas ni destructivas evidentes.

IMPRESIÓN:
Sin evidencias de diseminación secundaria Ateromatosis aortocoronaria calcificada.